TC DE TÓRAX
DESCRIPCIÓN DE HALLAZGOS: Aorta torácica de calibre normal en todos sus segmentos, sin calcificaciones parietales significativas en segmento ascendente y con leve calcificación del arco y aorta descendente. Troncos vasculares supraaórticos de configuración habitual. Pericardio fino, sin derrame. Superficies pleurales sin alteraciones. No se identifican adherencias del borde posterior del esternón al pericardio. Distancia del borde posterior esternal a la pared del ventrículo derecho de 9mm. Corazón de tamaño normal. Calcificaciones en vasos coronarios. No se identifican adenopatías mediastínicas. Vía aérea central principal permeable. No se observan focos de condensación ni nódulos pulmonares sospechosos. Bandas atelectásicas en ambas bases pulmonares. Esqueleto torácico sin lesiones agresivas.
IMPRESIÓN: Enfermedad ateromatosa de vasos coronarios. Leve ateromatosis aórtica, sin identificar calcificaciones significativas en aorta ascendente.